DESCRIPCIÓN DE HALLAZGOS:
Se logra adecuada opacificación de la arteria pulmonar, la que se observa aumentada de calibre a nivel de su tronco principal. Mide 32mm. En la rama de la língula se observa defecto de llene parcial y contenido hipodenso compatible con trombo, hacia distal los vasos se observan permeables. Árbol tráqueo-bronquial principal permeable. Tubo endotraqueal con extremo distal a 6cm de la carina. Grandes vasos mediastínicos de trayecto y calibre normal. Pequeñas adenopatías mediastínica, paratraqueales, para aórticas y prevasculares menores de 10mm. Pulmones de arquitectura conservada. Atelectasias basales derechas. Áreas de enfisema en ambos lóbulos superiores. Nódulo pulmonar cavitado de contornos irregulares en la língula, de 14mm. Hay moderado engrosamiento septal, en especial en lóbulos superior y medio derechos, asociado a opacidades difusas en vidrio esmerilado y a pequeños focos de condensación periféricos, hallazgos que pueden estar en el contexto de una congestión pulmonar. Leve derrame pleural bilateral. Corazón de tamaño normal con relación ventrículo derecho/ventrículo izquierdo menor a uno. Fractura del quinto arco costal posterior derecho. Sonda enteral con extremo distal dirigido al abdomen.

IMPRESIÓN:
Tromboembolismo pulmonar segmentaria que compromete la rama lingular. Signos sugerentes de congestión pulmar, no se puede descartar de que se trete de una etiología infecciosa. Signos de hipertensión pulmonar. Nódulo pulmonar cavitado izquierdo, indeterminado. Indispensable control evolutivo.